TC de tórax

Descripción de hallazgos:
Se obtuvo adecuada representación del territorio de la arteria pulmonar y sus ramas que no demuestran evidencias de tromboembolismo. Tronco de la arteria pulmonar de calibre normal. Corazón de tamaño conservado, sin dilatación del ventrículo derecho. Aorta torácica de calibre normal. No observo derrame pleural ni pericárdico. Parénquima pulmonar poco expandido, sin focos de condensación. Pequeñas opacidades nodulares subpleurales de menos de 4 mm, especialmente en el lóbulo inferior derecho, de aspecto inespecífico.

Impresión:
Sin evidencias de tromboembolismo pulmonar actual. Pequeños nódulos pulmonares de aspecto indeterminado.